INFORME DE TC DE TÓRAX
HALLAZGOS: Tráquea y bronquios principales permeables. Se identifica estenosis traqueal subglótica. Voluminosa masa que compromete el lóbulo superior izquierdo, la que mide que mide 98 x 85 x 99 mm en sus diámetros transverso, antero-posterior y longitudinal respectivamente, presenta centro hipodenso y se asocia a engrosamientos nodulares de la pleura parietal y severo derrame pleural ipsilateral con imagen nodular hiperdensa de 30 mm en el segmento basal posterior, adyacente al noveno arco costal. Atelectasia del lóbulo inferior izquierdo. Corazón aumentado de tamaño, pericardio sin alteraciones. Grandes vasos mediastínicos de trayecto y calibre normales. Adenopatías mediastínicas subaórticas de hasta 11 mm, adyacentes a la masa descrita. Esqueleto torácico sin lesiones traumáticas ni infiltrativas evidentes. A nivel abdominal de identifica aerobilia en el lóbulo hepático izquierdo. En el tercio superior de ambos riñones se identifican dos nódulos espontáneamente hiperdensos de 13 mm a derecha y 10 mm a izquierda.
IMPRESIÓN: Extensa masa del lòbulo superior izquierda de aspecto neoplásico, asociada a múltiples nódulos pleurales de menor tamaño, adenopatías mediastínicas y severo derrame pleural ipsilateral. Atelectasia del lóbulo inferiro izquierdo. Estenosis subglótica. Aerobilia. Imágenes nodulares hiperdensas en ambos riñones, no caracterizables en este estudio. Ateromatosis aórtica.